TC de tórax
Hallazgos: Árbol tráqueo bronquial principal permeable. No se observa imágenes de condensación. Atelectasias bibasales, mayor a derecha. No se observa nódulos pulmonares mayores a 4 mm. Leve derrame pleural derecho. Corazón de tamaño normal. Pericardio sin alteraciones. Grandes vasos mediastínicos de trayecto y calibre conservados. Como variante anatómica la arteria vertebral izquierda emerge directamente desde el cayado aórtico. Ateromatosis cálcica aórtica. Adenopatías paracardíacas derechas (2), la de mayor tamaño mide 23 x 10 mm. No se identifica lesiones óseas traumáticas ni destructivas en el esqueleto torácico. Pequeños nódulos hipodensos tiroideos bilaterales.
Impresión: Leve derrame pleural derecho. Adenopatías paracardíacas derechas. Ateromatosis aórtica y de arterias coronarias.